Informe de TC de tórax
Descripción de hallazgos: Vía aérea principal permeable. No se observa focos de condensación ni nódulos pulmonares sospechosos. Atelectasia subsegmentaria basal izquierda. No se observa derrame pleural. Superficies pleurales sin alteraciones. Grandes vasos mediastínicos permeables y de calibre conservado, con algunas placas de ateroma parietales aórticas. Corazón de tamaño normal. No se observa derrame pericárdico. Calcificaciones coronarias. Linfonodos mediastínicos de tamaño normal. Esqueleto torácico sin lesiones destructivas.
Impresión diagnóstica: Ateromatosis aortocoronaria.